INFORME DE TC DE TÓRAX
DESCRIPCIÓN DE HALLAZGOS: Árbol traqueo bronquial principal derecho permeable. Neumonectomía izquierda, con desviación de estructuras mediastínicas hacia este lado e hiperinsuflación del pulmón derecho compensatoria. No se observa masas o evidencias de recidiva en el muñón. Espacio post neumonectomía con pared pleural difusamente engrosada y leve contenido líquido, sin cambios con respecto a estudio previo. Enfisema paraseptal y centrolobulillar moderado, sin cambios en el pulmón derecho. No se observa focos de condensación. Pequeño nódulo en vidrio esmerilado de 5 mm en el segmento basal lateral del lóbulo inferior derecho (imagen 295), que ha permanecido estable desde 2013. Superficie pleural derecha sin alteraciones, sin derrame. Corazón de tamaño conservado. Pericardio sin alteraciones. Grandes vasos mediastínicos permeables y de calibre conservado. Calcificaciones parietales aórticas. No se observa linfonodos mediastínicos aumentados de tamaño. Esqueleto torácico sin alteraciones traumáticas ni infiltrativas evidentes. Espondilosis dorsal. Reservorio de quimioterapia en hemitórax derecho, con extremo distal del catéter proyectado en vena cava inferior.
IMPRESIÓN: Control post neumonectomía izquierda. Enfisema pulmonar moderado. Ateromatosis aórtica.